HALLAZGOS:
Árbol tráqueo-bronquial principal permeable. Grandes vasos mediastínicos de trayecto y calibre normal. Aterosclerosis aórtica y coronaria. Pulmones bien insuflados, sin imágenes de condensación ni nódulo mayores de 3 mm. Derrame pleural bilateral moderado asociado a atelectasia de todos los segmentos basales del LID y segmentarias del LII. No se observa linfonodos mediastínicos aumentados de tamaño. Corazón de tamaño normal. Derrame pericárdico moderado. No se observan lesiones óseas destructivas.

IMPRESIÓN DIAGNÓSTICA:
Derrame pleural bilateral moderado asociado a atelectasias bibasales Derrame pericárdico. Aterosclerosis aórtica y coronaria.